DESCRIPCIÓN DE HALLAZGOS:
Vía aérea central permeable. Pulmones adecuadamente insuflados, sin focos de condensación ni opacidades en vidrio esmerilado. No observan nódulos de aspecto sospechoso. Derrame pleural izquierdo de leve cuantía, con densidad cercana a la del agua. Corazón aumentado tamaño, con dilatación de ambas aurículas. Calcificaciones en el territorio coronario izquierdo y anillo valvular aórtico. Derrame pericárdico de leve cuantía. Grandes vasos mediastínicos de calibre normal. Ateromatosis aórtica y supraaórtica. No se observan linfonodos mediastínicos aumentado de tamaño. Hernia hiatal de pequeño tamaño. Nódulo tiroideo medio izquierdo hipodenso de 4 mm. No se observan lesiones óseas de agresivo. Acuñamiento anterior de T12, sugerente de fractura antigua.

IMPRESIÓN:
Derrames pleural izquierdo y pericárdico, de leve cuantía. Cardiomegalia. Ateromatosis aortocoronaria y supraaórtica.